Descripción de hallazgos: Árbol traqueo-bronquial principal permeable. No se observa imágenes de condensación. Nódulo cisural poligonal en segmento apicoposrterior del LSI de 4 mm, sin cambios. No se observa otros nódulos sólidos mayores de 4mm. Nódulo calcificado en LSI, benigno. Micronódulos periféricos centrolobulillares poco definidos en el lóbulo superior derecho, también sin cambios, pudieran corresponder a bronquiolitis respiratoria. Fino retículo subpleural en el lóbulo inferior derecho, ya presente en examen previo. Leve enfsema centrolobulillar. Superficies pleurales y pericardio sin alteraciones. Corazón de tamaño normal. Grandes vasos mediastínicos de trayecto y calibre normales. Ateromatosis de arterias coronarias y aórtica. No se observa linfonodos mediastínicos aumentados de tamaño. Algunos linfonodos mediastínicos calcificados. Esqueleto torácico sin lesiones traumáticas ni infiltrativas. Pequeño nódulo tiroideo derecho de 5mm.
Impresión diagnóstica: Pequeño nódulo cisural en LSI, estable, pudiera corresponder a linfonodo intrapulmonar. Leve enfisema pulmonar. Retículo subpleural del lóbulo inferior derecho compatible con enfermedad pulmonar difusa inicial. Ateromatosis aortocoronaria. Pequeño nódulo tiroideo derecho.